TC de tórax
Hallazgos: Se logra adecuado contraste a nivel de arteria pulmonar y ramas segmentarias. No se observan defectos de llene sugerentes de trombos. Arteria pulmonar a nivel de la bifurcación de calibre normal. Cámaras cardiacas de tamaño normal, sin desviación de septo y con relación VD/VI menor a 1. Grandes vasos mediastínicos de trayecto y calibre normal. Árbol tráqueo-bronquial principal permeable. Clips quirúrgicos en zona de resección del bronquio del lóbulo inferior derecho. Signos de lobectomia inferior derecha, con ascenso del hígado en defecto quirúrgico. No se visualizan imágenes de condensación ni nódulos. Se observa liquido en espacio postneumonectomia basal derecho. No se observa linfonodos mediastínicos aumentados de tamaño.
Impresión diagnóstica: Examen negativo para tromboembolismo pulmonar. Signos de lobectomía inferior derecha.